Tomografía computada de tórax
Descripción de hallazgos: Tráquea y bronquios principales permeables. Valoración del parénquima pulmonar limitada por movimiento respiratorio y adquisición en espiración, en éstas condiciones no se identifican nódulos o masas sospechosas. Atelectasias de ambos lóbulos inferiores, subsegmentarias. Superficies pleurales normales. Pericardio fino y sin derrame. Corazón aumentado de tamaño. Grandes vasos mediastino tortuosos, calcificación parietal de la aorta torácica, de predominio en arco y segmento descendente. No se demostró adenopatías en mediastino. Esófago torácico de características normales. Ganglios calcificados en el hilio pulmonar derecho y región subcarinal, compatibles con enfermedad granulomatosa antigua. En el esqueleto torácico no se demostró lesiones de tipo destructivas.
Impresión: Sin evidencias de diseminación neoplásica torácica. Ateromatosis aortocoronaria. Ganglios calcificados, residuales en hilio derecho y subcarinal.